Tomografía computada de tórax
Descripción de hallazgos: Tráquea y bronquios principales permeables. Nódulo subpleural de 5 mm en el segmento medial del lóbulo medio y nódulo subpleural calcificado de 3 mm en el segmento anterior del lobulo superior derecho, sin variaciones. No se observan otros nódulos pulmonares. Grandes vasos mediastínicos de configuración y calibre conservado. No se observan linfonodos hiliares o mediastínicos aumentados de tamaño. Corazón de tamaño normal.
Impresión: Pequeño nodulo pulmonar subpleural del lobulo medio de aspecto benigno (2 años estable en tamaño). Nodulo calcificado de aspecto benigno.